Tomografía computada de tórax
Antecedentes clínicos: Aneurisma de aorta abdominal infrarrenal.
Descripción de hallazgos: Placas de ateroma en la pared aórtica en su trayecto que compromete principalmente el cayado y aorta descendente. Leve dilatación de la raiz aórtica y región tubular de la aorta ascendente, de hasta 42 mm. Troncos supraaórticos permeables y de calibre normal. La medidas de la aorta son las siguientes: Anillo valvular: 24 mm. Región sinusal: 42 mm. Cuyo seno tubular: 32 mm. Aorta ascendente: 41 mm. Cayado aórtico. 30 mm. Aorta descendente: 29 mm. Aorta descendente distal: 28 mm. Placas de ateroma en arterias coronarias. Circulación pulmonar conservada. Corazón de tamaño normal. No se observan linfonodos mediastínicos o hiliares aumentados de tamaño. Tráquea y bronquios permeables, de calibre normal. Enfisema pulmonar centrolobulillar y paraseptal mayor en lóbulos superiores. No se observan focos de condensación ni nódulos sospechosos. No se observa derrame pleural. No se identifican lesiones óseas.
Impresión: Aterosclerosis aórtica. Leve dilatación de aorta ascendente y de la raíz aórtica. Enfisema pulmonar.